TC de tórax
Hallazgos: Estudio limitado por movimiento respiratorio. Tráquea y bronquios principales permeables. No han aparecido focos de condensación ni nódulos pulmonares sospechosos. Vidrio esmerilado subpleural en la porción dependiente de los lóbulos inferiores parcialmente valorable por los artefactos de movimiento.
Impresión: Superficies pleurales sin alteraciones. Corazón de tamaño normal. Calcificaciones coronarias y del plano valvular mitral. Derrame pericárdico laminar. Clips quirúrgicos epicárdicos. Grandes vasos mediastínicos trayecto y calibre normal. No se observan linfonodos aumentado de tamaño. Esqueleto torácico sin lesiones traumáticas ni destructivas. Alambres de esternotomía continuas. Impresión: Sin signos de diseminación torácica. El compromiso intersticial de ambas bases pulmonares impresiona de similar extensión que en estudio previo. Resto del estudio sin cambios significativos.